INFORME DE TC DE TÓRAX
HALLAZGOS: Árbol tráqueo-bronquial principal permeable. No se identifica focos de condensación. Persiste nódulo pulmonar sólido en el segmento superior del lóbulo inferior derecho (imagen 79), de menor tamaño respecto a estudio previo, actualmente mide 3 mm (antes medía 5 mm). Mínimo enfisema pulmonar, sin cambios. No se observa derrame pleural. Pericardio sin alteraciones. Corazón de tamaño normal. Se identifica defectos de llene sugerente de trombo en ramas subsegmentarias basales posteriores derechas. El tronco de la arteria pulmonar es de calibre normal, mide 21 mm. La vena yugular interna izquierda es pequeña, ¿trombosis crónica?. El resto de los grandes vasos mediastínicos es de trayecto y calibre normales. Calcificaciones parietales aórticas. No se observan linfonodos mediastínicos aumentados de tamaño. Reservorio de quimioterapia en región pectoral izquierda con catéter cuyo extremo distal se ubica en vena cava superior. Esqueleto torácico sin lesiones traumáticas ni infiltrativas evidentes.
IMPRESIÓN: Nódulo pulmonar sólido derecho, de menor tamaño respecto a estudio previo. Signos de tromboembolismo pulmonar subsegmentario basal derecho. Resto sin cambios significativos.